Informe de TC de tórax

Hallazgos:
Examen técnicamente adecuado, con buena opacificación de la arteria pulmonar y sus ramas. No se observan defectos de llene en el árbol arterial pulmonar compatibles con trombos. Tronco de la arteria pulmonar de 27 mm de diámetro. Cámaras cardiacas de tamaño conservado, con relación VD/VI < 1. Grandes vasos mediastínicos sin alteraciones. No se observan linfonodos mediastínicos aumentados de tamaño. Superficies pleurales y pericardio sin alteraciones. Atelectasias subsegmetarias bibasales Árbol traqueo-bronquial principal permeable. Pulmones adecuadamente insuflados, sin imágenes de condensación. En el segmento posterior del lóbulo superior derecho se identifica un nódulo en vidrio esmerilado que mide 6mm. Tres imágenes cistoideas en el lóbulo inferior izquierdo de hasta 9 mm.

Impresión diagnóstica:
Examen sin evidencias de tromboembolismo pulmonar. Nódulo en vidrio esmerilado de 6 mm en el segmento posterior del LSD. Atelectasias subsegmetarias bibasales.